TC de tórax
Descripción de hallazgos: Presencia de marcado artefacto de movimiento lo cual deteriora la calidad de la imagen. En éstas condiciones: Tráquea y bronquios principales permeables. Engrosamiento septal liso difuso bilateral de predominio perihiliar, algo más acentuado en ambas bases pulmonares asociado a leve derrame pleural bilateral en contexto de congestión pulmonar. No se visualizan focos de condensación categóricos. Atelectasias subsegmentarias bibasales de aspecto hipoventilatorio. Grandes vasos mediastínicos de calibre normal. Severa ateromatosis cálcica de la aorta y de troncos supraaórticos. Tronco de la arteria pulmonar mide 27 mm. Corazón aumentado de tamaño a expensas de las cavidades izquierdas. No visualizo derrame pericárdico. Linfonodos mediastínicos prominentes, sin caracteres de adenopatías. Tiroides aumentada de tamaño con lóbulo izquierdo prominente y extensión a mediastino superior, con algunos nódulos de hasta 13 mm. Severos cambios degenerativos multisegmentarios de la columna cérvico dorsal. Acuñamiento del cuerpo vertebral de D7, asociado a las en espacios intervertebrales adyacentes.
Impresión: Signos de congestión pulmonar. Cardiomegalia global. Severa ateromatosis cálcica de aorta y troncos supraaórticos. Bocio tiroideo multinodular. Acuñamiento del cuerpo vertebral de D7. Severos cambios degenerativos multisegmentarios de la columna cervicodorsal.